Descripción de hallazgos:
Árbol traqueo bronquial principal permeable. Parénquima pulmonar de estructura conservada, sin focos de condensación. Nódulos subpleurales sin cambios con examen previo. Grandes vasos mediastínicos de calibre normal. Placa ateromatosa ulcerada y polipoide en el arco aórtico sin cambios. Corazón aumentado de tamaño. Pericardio sin alteraciones. Lesiones escleróticas clavicular derecha, escapular derecha, vertebrales y costales sin cambios con examen previo. Esteatosis hepática difusa.

Impresión diagnóstica:
Nódulos pulmonares y lesiones escleróticas óseas sin cambios con estudio anterior.